TC DE TÓRAX
HALLAZGOS: En el territorio vascular pulmonar no se observan defectos de llenado. El tronco de la arteria pulmonar principal mide 25 mm. La relación ventrículo derecho - ventrículo izquierdo es menor de 1. La aorta ascendente mide 35 mm. y la descendente 25 mm. Linfonodos mediastínicos de tamaño normal. Condensación en ambos lóbulos inferiores asociado a engrosamiento bronquial, secreciones bronquiales y nódulos centrolobulillares, algunos con morfología de árbol en brote compatible con neumonía. No se observa derrame pleural. Sonda enteral avanzada hacia el abdomen.
IMPRESIÓN: Sin hallazgos de tromboembolismo pulmonar. Neumonía basal bilateral.